Tomografía computada de tórax

Descripción de hallazgos:
Árbol tráqueo-bronquial principal permeable. tráquea y bronquios disminuidos de calibre por adquisición en espiración. Engrosamiento de paredes bronquiales, mas evidente en lóbulos inferiores. Marcada hiperinsuflación de los segmentos basales del LID asociado a opacidades ramificadas , parcialmente calcificadas sugerentes de broncoceles. No se observan focos de condensación ni nódulos sospechosos. Grandes vasos mediastínicos de trayecto y calibre normal. Palcas de ateroma calcificadas en el arco aórtico. Corazón de tamaño normal. Superficie pleural y pericárdica sin alteraciones. No se observa linfonodos mediastínicos aumentados de tamaño. Linfonodo calcificado subcarinal. Esqueleto óseo sin lesiones destructivas.

Impresión:
Múltiples broncoceles en el LID. Ateromatosis aórtica.